INFORME DE TC DE TÓRAX
HALLAZGOS: Artefacto de movimiento respiratorio. Árbol tráqueo bronquial principal permeable. Moderado derrame pleural bilateral, homogéneo, sin engrosamiento ni realce pleural asociado, a derecha se extiende a la cisura menor. Atelectasia parcial de los lóbulos inferiores. No se observa focos de condensación ni nódulos de carácter sospechoso. Pericardio sin alteraciones. Corazón de tamaño aumentado, con marcado crecimiento de las aurículas. Calcificación del anillo mitral. Tronco de la arteria pulmonar dilatado, mide 31 mm. Resto de grandes vasos mediastínicos de calibre y trayecto normales. Placas de ateroma ascendente calcificadas aórticas. Calcificaciones en arterias coronarias. Elongación y tortuosidad del origen de la arteria vertebral izquierda. No se observa linfonodos mediastínicos de tamaño aumentado. Fractura por acuñamiento del cuerpo vertebral de T12, con leve deformidad del muro posterior. Nódulos tiroideos bilaterales hipodensos de hasta 18 mm.
IMPRESIÓN: Derrame pleural bilateral moderado. Cardiomegalia. Leve dilatación de la arteria pulmonar. Ateromatosis aortocoronaria. Acuñamiento de T12. Nódulos tiroideos bilaterales.